Hallazgos:
Árbol traqueo-bronquial principal permeable. Pulmones adecuadamente insuflados. Foco de condensación en el segmento superior del lóbulo inferior izquierdo. Otro foco de condensación más pequeño en los segmentos basales izquierdos., afectando principalmente al segmento basal posterior. Imagen nodular, mal definida, en vidrio esmerilado, adyacente al foco de condensación principal, de 12mm. A derecha se observan algunas opacidades centrolobulillares y en árbol en brote en segmentos basales y segmento superior del lóbulo inferior. Leve a moderado enfisema centrolobulillar, de predominio en lóbulos superiores. No se observa derrame pleural ni pericárdico. Grandes vasos mediastínicos sin alteraciones. Linfonodos mediastínicos de tamaño normal. Corazón de tamaño normal

Impresión:
Focos de condensación en los segmentos superior y segmentos basales del lóbulo inferior izquierdo. Imagen nodular en vidrio esmerilado, adyacente al foco de condensación principal, que puede estar en contexto inflamatorio infeccioso.Opacidades centrolobulillares y en árbol en brote a derecha sugerentes de focos de bronquiolitis inflamatorio infecciosa. Leve a moderado enfisema centrolobulillar. Se sugiere controlar